Tomografía computada de tórax
Hallazgos: Árbol traqueo bronquial principal permeable. No se observan focos de condensación ni nódulos pulmonares sospechosos. Enfisema pulmonar de predominio paraseptal en los lóbulos superiores. Aumento atenuación en vidrio esmerilado parcheado, opacidades lineales irregulares y retículo de predominio cortical y periférico, asociado a algunas bronquiectasias por tracción, mayor en segmentos medios. Sin cambios significativos respecto a estudio previo. Superficies pleurales y pericardicas sin alteraciones. Grandes vasos mediastino de trayecto y calibre conservado. Corazón de tamaño normal. No se observan linfonodos hiliares ni medisticos mayores a 10 mm. No se observan lesiones óseas destructivas. Masa suprarrenal derecha sin cambios de tamaño.
Impresión: Enfisema pulmonar. Enfermedad pulmonar intersticial sin cambios.